TC de tórax

Hallazgos:
Vía aérea principal permeable, con secciones traqueal. Tubo endotraqueal con extremo distal a 39 mm de la carina. Atelectasias subsegmentarias bibasales. No se observa focos de condensación ni nódulos pulmonares sospechosos. No se observa derrame pleural. Grandes vasos mediastínicos de calibre conservado. Corazón de tamaño normal. No se observa derrame pericárdico. Catéter yugular derecho con extremo distal en vena cava superior. No se observa adenopatías mediastínicas. Sonda enteral avanzada a estómago. Esqueleto torácico sin lesiones destructivas. Irregularidad del arco anterior de la tercera costilla derecha, que puede ser secuelar traumático.

Impresión diagnóstica:
Sin hallazgos significativos.